TC de tórax

Hallazgos:
Árbol traqueo-bronquial principal permeable. Leve enfisema centrolobulillar. Imagen quística de 12 mm en el segmento anterior del lóbulo medio. Atelectasia subsegmentaria basal derecha. Fenómenos hipoventilatorios en ambas bases pulmonares. Superficies pleurales y pericardio sin alteraciones. Corazón de tamaño normal. Calcificaciones coronarias. Dilatación de la aorta ascendente, que alcanza 44 mm.. Extensa ateromatosis cálcica aórtica y de vasos supra aórticos. No se observan linfonodos mediastínicos aumentados de tamaño. Esqueleto torácico sin lesiones traumáticas ni infiltrativas evidentes. Alambres de cerclaje esternal continuos.

Impresión:
Leve enfisema pulmonar. Imagen quística en lóbulo medio. Ateromatosis aórtica y de vasos supra aórticos. Dilatación de aorta ascendente a 44 mm. Enfermedad coronaria operada.